Informe de TC de tórax

Antecedentes:
Neoplasia de glándulas salivares en control. Se compara con tomografía de marzo de 2018.

Descripción de hallazgos:
Los nódulos pulmonares bilaterales han aumentado de tamaño p.ej. en el lóbulo inferior derecho de 11 mm mide 13 mm (imagen 193) y en el pulmón izquierdo un nódulo del lóbulo superior que medía 9 mm, mide 13 mm (imagen 125). Ha aumentado la lesión pleural izquierda, medía 10 mm de grosor y actualmente 23 mm. Leve derrame pleural izquierdo asociado. Además actualmente se observa engrosamiento nodular pleural izquierdo no presente previamente. Aorta torácica y arteria pulmonar de calibre conservado. Corazón de tamaño normal. No se observan adenopatías hiliares o mediastínicas. Persiste una lesión ósea predominantemente lítica de T10 con aumento de partes blandas adyacente mayor que en estudio anterior

Impresión:
Aumento de tamaño de nódulos pulmonares. Aumento del compromiso metastásico pleural izquierdo. Metástasis ósea.